Tomografía computada de tórax
Descripción de hallazgos: Examen técnicamente adecuado, con buena opacificación de la arteria pulmonar y sus ramas. Defectos de llene en el árbol arterial pulmonar compatibles con trombos en arterias segmentarías para los segmentos basales medial anterior y lateral derechos. Tronco de la arteria pulmonar de 25 mm de diámetro. Cámaras cardiacas de tamaño conservado, con relación VD/VI < 1. Grandes vasos mediastínicos sin alteraciones. No se observan linfonodos mediastínicos aumentados de tamaño. Árbol traqueo-bronquial principal permeable. Derrame pleural bilateral mayor a izquierda con atelectasia bi basal. Ascenso de hemi diafragma izquierdo. Tiroides aumentada de tamaño de forma difusa. Sonda enteral con extremo distal en estomago.
Impresión: Tromboembolismo pulmonar segmentario basal derecho, según lo descrito. Derrame pleural bilateral mayor a izquierda con atelectasia bi basal. Bocio difuso.